TC de tórax
Hallazgos: Tráquea y bronquios centrales permeables. Opacidades pulmonares en “árbol en brote” en el segmento posterior del lóbulo superior derecho, y superior e inferior e inferior derecho, y en menor medida el lóbulo superior izquierdo. En el segmento medial del lóbulo medio hay una lesión pulmonar compuesta por múltiples quistes y una pequeña área sólida adyacente, periférica, lesión que en total mide 2,7 cm, de naturaleza incierta. Condensación atelectásica de los segmentos posteriores de ambos lóbulos inferiores. Derrame pleural bilateral de moderada cuantía, sin realce de hojas pleurales. No hay evidencias de derrame loculado. Aorta torácica y arteria pulmonar de calibre normal, defecto de llene compatible con tromboembolismo en la arteria interlobar izquierda parcialmente oclusivo. Corazón de tamaño normal. No hay derrame pericárdico. Edema generalizado del tejido adiposo celular subcutáneo y mediastínico. Sonda enteral por esófago torácico con extremo distal dirigido al abdomen. Vía venosa derecha con extremo distal en vena cava superior.
Impresión: Edema generalizado. Derrame pleural bilateral. Tromboembolismo pulmonar a izquierda. Opacidades pulmonares sugerentes de bronquiolitis. Lesión periférica pulmonar del lóbulo medio de naturaleza incierta.